Tomografía computada de tórax
Antecedentes clínicos de shock séptico. Se dispone tomografía computada previa del 25 de abril del 2019 para comparar. Hallazgos. Tráquea y bronquios de calibre normal, permeables. Secreciones traqueales. Tubo endotraqueal en buena ubicación. Resolución de focos parcheados de relleno alveolar pulmonar bilateral de carácter congestivo. No se han agregado áreas de condensación ni lesiones nodulares pulmonares. Derrame pleural bilateral, de menor cuantía respecto del estudio previo. Atelectasia pasiva en ambos lóbulos inferiores adyacentes. Bandas atelectásicas subsegmentarias en lóbulo inferior derecho y en língula, sin cambios. Corazón de tamaño normal. Escaso líquido pericárdico. Arteria pulmonar sin variación. Aorta de calibre normal, con ateromatosis cálcica sin cambios. Catéteres venosos subclavio izquierdo y yugular derecho con extremo distal en vena cava superior. No se han agregado adenopatías en mediastino. Linfonodos axilares derecho, sin variación. No se han agregado lesiones óseas. Edema en tejido son subcutáneo del cuello visible a derecha de carácter inespecífico.
Impresión diagnóstica: Resolución de la congestión pulmonar. Leve derrame pleural bilateral, de menor cuantía respecto del control previo. Edema del tejido celular subcutáneo del cuello visible, de carácter inespecífico. Resto sin variación.